ANTECEDENTES CLÍNICOS:
Obs. tromboembolismo pulmonar.

DESCRIPCIÓN DE HALLAZGOS:
Adecuado contraste de la arteria pulmonar y ramas principales. No se observa defectos de lleno sugerentes de trombos. Tronco de la arteria pulmonar de calibre normal, mide 29 mm. Aorta torácica de calibre conservado, con placas de ateroma mixtas parietales. Corazón de tamaño conservado, con una relación VD/VI menor de 1. Calcificaciones coronarias. Leve a moderado derrame pericárdico. Linfonodos mediastínicos de tamaño normal. Tiroides algo aumentada de tamaño, con algunos nódulos hipodensos a izquierda. Derrame pleural laminar bilateral, algo mayor a derecha. Vía aérea principal permeable. Engrosamiento bilateral de las paredes bronquiales. No se observa focos de condensación. Atelectasias bibasales. No se observa nódulos pulmonares sospechosos. Esqueleto torácico sin lesiones destructivas. Cambios de aspecto postquirúrgico en fosa lumbar derecha, con hernia asociada que contiene tejido adiposo y asas de colon.

IMPRESIÓN:
Sin evidencias de tromboembolismo pulmonar. Derrame pleural laminar bilateral y derrame pericárdico. Ateromatosis aortocoronaria.